TC de tórax
Hallazgos: Examen técnicamente adecuado, con buena opacificación de la arteria pulmonar y sus ramas. Pequeño defecto de llene lineal en rama de la arteria pulmonar para el segmento basal posterior derecho. El tronco de la arteria pulmonar mide 26mm de diámetro. Cámaras cardiacas de tamaño conservado., con relación VD/VI <1. Grandes vasos mediastínicos de trayecto y calibre conservados. Placas calcificadas en vasos supraaórticos, aorta y vasos coronarios. Adenopatía subcarinal de hasta 10mm. No se observan otros linfonodos mediastínicos y aumentados de tamaño Pericardio sin alteraciones. No se identifica derrame pleural significativo. Árbol traqueobronquial principal permeable, con secreciones aspecto mucoso traqueales. Nódulos centrolobulillares y opacidad en vidrio esmerilado bilaterales, que predominan en LM, ambos lóbulos inferiores y en segmento posterior de lóbulo superior derecho. Además de observan pequeños focos de relleno alveolar bibasales, mayores a derecha, identificando un pequeño foco de condensación en el segmento superior del lóbulo inferior derecho. Se asocian a engrosamiento bronquial difuso y septal que predominan en el lóbulo inferior derecho. Atelectasias subsegmentarias bilaterales. Enfisema paraseptal y centroacinar de predominio en lóbulos superiores. Numerosas lesiones óseas de aspecto agresivo, localizadas en cuerpos vertebrales dorsales, esternón, clavículas, arcos costales bilaterales, humeral bilateral y escápulas. Glándula tiroides aumentada de tamaño, con discreta extensión hacia el mediastino superior. Nódulos suprarrenales bilaterales, de aspecto masiforme a izquierda y con densidad mayor a 30 UH, de naturaleza indeterminada por este método estudio.
Impresión: Tromboembolismo pulmonar de una rama segmentaria del lóbulo inferior derecho, sin signos de sobrecarga ventricular derecha. Pequeño foco de condensación e imágenes relleno alveolar, nódulos centrolobulillares y opacidad en vidrio esmerilado de aspecto inflamatorio infeccioso. Enfisema pulmonar leve. Ateromatosis aortocoronaria y de vasos supraaórticos. Múltiples lesiones óseas en esqueleto torácico axial y periférico compatible con metástasis. Nódulos suprarrenales bilaterales, de naturaleza indeterminada. Bocio.